Informe de TC de tórax

Hallazgos:
Vía aérea central permeable. Tapones mucosos en bronquiolos del lóbulo medio. Engrosamiento pleural apical derecho parcialmente calcificado, asociado a atelectasias retráctiles y a bronquiectasias cilíndricas y varicosas en los segmentos apical y posterior del LSD, de aspecto cicatricial. Las lesiones fibroretractiles de este lobulo se observan irrigadas por ramas de la arteria bronquial y ramas sistémicas aparentemente originadas en arteria subclavia derecha Nódulo sólido de 3 mm en segmento apical (imagen 108). También se identifican bandas atelectásicas y bronquiectasias cilíndricas en el segmento anterior del lóbulo superior derecho, con nódulos sólidos aislados de hasta 8 mm (imagen 149, 166 y 180). No se observa focos de condensación. Moderado derrame pleural derecho, de bordes convexos sugerentes de loculación y componente cisural, que determina atelectasia pasiva parcial del lóbulo inferior derecho. Realce lineal de las hojas pleurales, sin nódulos ni masas. Placas parcialmente calcificadas pleurales parietales posterosuperior izquierda. Corazón de tamaño normal. Placas de ateroma cálcicas en arterias coronarias. Grandes vasos mediastínicos de trayecto calibre normal. Placas de ateroma cálcicas en arco aórtico, aorta descendente y troncos supraaórticos. No se observan adenopatías mediastínicas, hiliares ni axilares. Dilatación y tortuosidad de la arteria bronquiales en ambos hilios pulmonares de hasta 3 mm. Lesión quística de 52 mm renal izquierda. Placa de ateroma predominantemente hipodensa ulcerada aórtica infrarrenal. No se observa lesiones óseas de aspecto agresivo.

Impresión:
Moderado derrame pleural derecho con signos de organización. Engrosamiento pleural parcialmente calcificado con atelectasias y bronquiectasias en LSD de aspecto cicatricial posiblemente post TBC. Nódulos pulmonares en lóbulo superior derecho, el mayor en el segmento anterior.